TC de tórax
Descripción de hallazgos: Vía aérea central principal permeable. No identifico imágenes de condensación ni nódulos pulmonares sospechosos. Se ha resuelto el derrame pleural bilateral. Corazón de tamaño normal. Pericardio fino, sin derrame. Calcificaciones coronarias en DA. Grandes vasos mediastínicos de calibre conservado. Tronco de la arteria pulmonar de calibre normal. Significativa disminución de tamaño de las múltiples adenopatías mediastínicas e hiliares bilaterales. Por ejemplo el conglomerado adenopático de mayor tamaño en mediastino anterior, actualmente no muestra efecto de masa y mide 27 x 22mm (antes 55 x 37 mm). También se observan de significativo menor tamaño las adenopatías axilares y cervicales bilaterales, siendo actualmente la mayor, una axilar izquierda de 16mm (antes de 29 mm). Prácticamente ya no son visibles las adenopatías retropectorales, retrocrurales, epipericárdicas y paravertebrales derechas. Lesión focal lítica y de bordes escleróticos en cuerpo vertebral de T1, que mide 16 mm de diámetro mayor y otra lesión de similares características y menor tamaño en su proceso espinoso, que no han variado significativamente. Resolución de los cambios de aspecto edematoso de las partes blandas de la pared torácica.
Impresión: Disminución significativa de tamaño del conglomerado adenopático mediastínico y de las múltiples adenopatías mediastinicas, axilares y cervicales. Prácticamente ya no son visibles las adenopatías que eran de menor tamaño y de ubicación retrocrural, retropectorales y epipericárdicas. Resolución del derrame pleural bilateral y de los cambios edematosos de la pared torácica. Ateromatosis coronaria. Lesión focal en cuerpo y proceso espinoso de T1, de naturaleza indeterminada.